Tomografía computada de tórax

Hallazgos:
Se obtiene contraste adecuado de la arteria pulmonar y sus ramas. El tronco de la arteria pulmonar mide 2,7 cm de diámetro. No identifico defectos de llene sugerentes de trombo. Árbol traqueobronquial principal permeable. Focos de condensación en ambos lóbulos inferiores asociado a imágenes de “árbol en brote”. Áreas de de atenuación en vidrio esmerilado en forma difusa que podrían ser parte de un cuadro infeccioso o manifestación inicial de un síndrome de distrés respiratorio. Parece menos probable que corresponda a manifestación de edema dado a la ausencia de septos engrosados y engrosamiento del intersticio axial. No se observa linfonodos mediastínicos aumentados de tamaño. Aumento del tamaño cardiaco. Calcificaciones parietales aórticas.

Impresión:
Examen negativo para tromboembolismo actual. Las alteraciones descritas son compatibles con un cuadro infeccioso multifocal.